Hallazgos:
Árbol tráqueo-bronquial principal permeable. Estructuras vasculares mediastínicas sin alteraciones, salvo una variante anatómica (arteria subclavia derecha aberrante). Nodulo pulmonar de 3,8 mm en el segmento anterior del lóbulo superior izquierdo. Nódulo de 3 mm en el plano de la cisura pleural mayor a izquierda. Nódulo de 3,5 mm en el segmento basal anteromedial del lobulo inferior izquierdo. No se observa linfonodos mediastínicos aumentados de tamaño. Corazón de tamaño normal. Vesícula biliar de pared engrosada y con un cálculo en el bacinete.

Impresión:
Pequeños nódulos pulmonares de naturaleza indeterminada. Arteria subclavia derecha aberrante. Colelitiasis. Pared vesicular engrosada.